Tomografía computada de tórax

Descripción de hallazgos:
Árbol traqueo-bronquial principal permeable. Atelectasia parcial del segmento lateral del lóbulo medio, segmento basal posterior y lateral derecho y condensación atelectásica del segmento inferior de la lingula y lóbulo inferior izquierdo. Engrosamiento septal y peribroncovascular bilateral, predominantemente en segmentos apicales. Derrame pleural bilateral, de moderada cuantía a izquierda. Corazón aumentado de tamaño. Pericardio sin alteraciones. Tronco de la arteria pulmonar aumentado de calibre, mide 32 mm. No se observan linfonodos mediastínicos aumentados de tamaño.

Impresión:
Condensación atelectásica del segmento inferior de la língula y lóbulo inferior izquierdo. Derrame pleural bilateral, de moderada cuantía a izquierda. Atelectasia parcial del segmento lateral del lóbulo medio y segmento basal lateral y posterior derecho. Signos de congestión pulmonar. Corazón aumentado de tamaño. Leve dilatación de la arteria pulmonar.